TOMOGRAFÍA COMPUTADA DE TÓRAX
DESCRIPCIÓN DE HALLAZGOS: Árbol tráqueo bronquial principal permeable. Adecuada insuflación pulmonar. No se observa enfisema pulmonar. Pequeño engrosamiento nodular de aspecto inespecifico en el plano de la cisura pleural mayor a derecha, de aproximadamente 5 mm de diámetro, Corazón de tamaño normal. No se observa linfonodos mediastínicos mayores a 10 mm. No se observa derrame pericárdico.
IMPRESIÓN: Pequeño nódulo de carácter inespecifico en el plano de la cisura pleural mayor a derecha.